Tomografía computada de tórax

Descripción de hallazgos:
Traquea y bronquios principales permeables. Persisten múltiples nódulos pulmonares sólidos similares al estudio previo No se observan nuevos nódulos. Disminución de tamaño de las adenopatías axilares y supraclaviculares, en similar número. Por ejemplo la adenopatía axilar izquierda, que en el estudio previo medía 53 mm actualmente mide 31 mm. Otra adenopatía axilar derecha medía 32 mm y en el estudio actual 23 mm. Aorta y arteria pulmonar de calibres normales. No se observan condensaciones. No se observa derrame pleural ni neumotórax.

Impresión:
Control linfoma con disminución de tamaño de adenopatías axilares bilaterales y supraclavicular izquierda. Lesiones pulmonares estables.